DESCRIPCIÓN DE HALLAZGOS:
Vía aéra principal permeable. No se observa imágenes de condensación. Atelectasias subsegmentarias en los lóbulos inferiores. Nódulo de 7 mm en segmento superior del lóbulo inferior derecho (imagen 157). Dos nódulos pulmonares de 2 y 9 mm en el segmento superior del lóbulo inferior izquierdo (imagen 126 y 143). No se observa derrame pleural ni neumotórax. Grandes vasos mediastínicos de trayecto y calibre normales. Corazón aumentado de tamaño, con crecimiento de la aurícula izquierda. No se observa linfonodos mediastínicos mayores de 10 mm. Linfonodos calcificados mediastínicos derechos. Pequeña hernia diafragmática posterior derecha con contenido adiposo. Lesión focal hepática de aproximadamente 9,8 cm.

IMPRESIÓN DIAGNÓSTICA:
Nódulos pulmonares bilaterales compatibles con metástasis. Cardiomegalia con crecimiento de la aurícula izquierda. Lesión focal hepática de naturaleza indeterminada.